Informe de TC de tórax

Descripción de hallazgos:
Árbol traqueo-bronquial principal permeable. Bronquiectasias cilíndricas en los segmentos basales de los lóbulos inferiores. Pulmones adecuadamente insuflados, sin imágenes de condensación. Nódulo calcificado de 2 mm en el segmento apical del LSD de aspecto benigno (Imagen 54). No se aprecian nódulos sospechosos. Superficies pleurales y pericardio sin alteraciones. Corazón de tamaño normal. Grandes vasos mediastínicos de trayecto y calibre normales. No se observa linfonodos mediastínicos aumentados de tamaño. Sin lesiones óseas traumáticas ni destructivas. Lesión hipodensa parcialmente nodular en el lóbulo tiroideo derecho. Quiste hepático. Pequeñas cálculos renales.

Impresión:
Estudio de etapificación de cáncer de colon sin evidencias de diseminación torácica. Bronquiectasias cilíndricas basales.